TOMOGRAFÍA COMPUTADA DE TÓRAX
HALLAZGOS: Tráquea y bronquios principales permeables. Tenue vidrio esmerilado subpleural en porciones dependientes del lóbulo inferior izquierdo, sin fibrosis asociada. Nódulos pulmonares calcificados del segmento apical del lóbulo superior derecho, benignos. Quiste pulmonar aislado de 10 mm en el segmento basal lateral del lóbulo inferior izquierdo. No se observan focos de condensación ni nódulos pulmonares sospechosos. Superficies pleurales sin alteraciones. Corazón de tamaño normal. Pericardio fino. Tronco de arteria pulmonar mide 30 mm. Aorta torácica de calibre normal, con leve ateromatosis. No se observan linfonodos aumentados de tamaño. Esqueleto tóracico sin lesiones traumáticas ni destructivas. Tiroides levemente aumentada de tamaño. Llama la atención linfonodos abdominales superiores agrupados, levemente aumentados de tamaño, de hasta 12 x 9 mm.
IMPRESIÓN: Tenue vidrio esmerilado subpleural del LII, inespecífico. Leve dilatación de la arteria pulmonar. Ganglios abdominales superiores levemente aumentados de tamaño. Se sugiere estudio abdominal.